TOMOGRAFÍA COMPUTADA DE TÓRAX
HALLAZGOS: Aorta torácica de calibre y trayecto conservados en todos sus segmentos. Medidas de la aorta: Segmento Medida (mm) Anillo valvular aórtico 23 Porción sinusal 34 Unión sino-tubular 23 Aorta ascendente proximal 32 Aorta ascendente distal 29 Arco aórtico transverso 28 Arco aórtico distal 24.5 Istmo 27 Aorta descendente 28 Aorta infradiafragmática 25 Aorta a la altura del tronco celíaco 18 (28) Aorta a la altura de la arteria mesentérica superior 22 Aorta a la altura de las arterias renales 21 Aorta infrarrenal 15 Tronco de la arteria pulmonar de 22 mm de diámetro. Corazón de tamaño normal. Válvula aórtica y arteria coronaria descendente anterior con placas calcificadas. Placas ateromatosas mixtas en el arco aórtico y en la aorta descendente, de bordes irregulares, de aspecto inestable, sin signos de disección. Linfonodos mediastínicos de tamaño normal. Superficies pleurales y pericardio sin alteraciones. Árbol traqueo-bronquial principal permeable. Pulmones adecuadamente insuflados, leve enfisema centrolobulillar sin imágenes de condensación ni nódulos. Atelectasias subsegmentarias bibasales. Esqueleto torácico sin lesiones.
IMPRESIÓN: Ateromatosis aórtica con placas mixtas. Calcificación coronaria descendente anterior y anillo valvular aórtico. Leve enfisema centrolobulillar.